HALLAZGOS:
Se observa densidades reticulares comprometiendo difusamente ambos campos pulmonares, de distribución cortical y en algunas zonas central, sin evidencias de panal. Se asocia a bronquiolectasias por tracción, lo que sugiere fibrosis. Linfonodos mediastínicos discretamente aumentados de tamaño. Los mayores alcanzan 13 mm de diámetro. Cámaras cardiacas de tamaño normal. El tronco de la arteria pulmonar se observa de calibre dentro de rangos normales (2,5 cm). Abundantes placas calcificadas en las paredes aórticas.

IMPRESIÓN:
Enfermedad pulmonar difusa con elementos de fibrosis. El patrón no es característico de UIP. Ateromatosis calcica aortica.